TC de tórax
Hallazgos: Vía aérea principal permeable. No se observa imágenes de condensación. Nódulo pulmonar sólido de 4 mm en el segmento superior del lóbulo inferior derecho. No se observa derrame pleural ni neumotórax. Grandes vasos mediastinito de trayecto y calibre normales, con algunas placas de ateromas calcificadas parietales aórticas. Corazón de tamaño normal. Linfonodos mediastínicos de tamaño normal. Lesión focal hipodensa hepática de 44 mm en el lóbulo izquierdo de aspecto quístico. Imagen calcificada en relación al cuello de la vesícula que pudiera corresponder a cálculo.
Impresión: Pequeño nódulo pulmonar de naturaleza indeterminada. Ateromatosis cálcica aórtica.